Tomografía computada de tórax
Hallazgos: Tráquea permeable. Se identifican secreciones en el bronquio principal izquierdo. Se observa enfisema centrolobulillar bilateral, mayor en las regiones superiores. Ascenso del hemidiafragma derecho. Moderado derrame pleural bilateral, mayor a derecha. Atelectasia completa del lóbulo inferior izquierdo y parcial del lóbulo inferior derecho. Corazón de tamaño normal. Pericardio sin alteraciones. Grandes vasos mediastínicos de calibre conservado. El tronco de la arteria pulmonar mide 27 mm. Se identifica un linfonodo paratraqueal inferior izquierdo aumentado de tamaño, mide 10 mm. Se identifica una tiroides aumentada difusamente de tamaño, de aspecto multinodular, con calcificaciones gruesas en su espesor, cuyo lóbulo derecho se extiende hacia la cavidad torácica en el espacio prevascular. Fracturas por aplastamiento de vertebras dorsales y lumbares.
Impresión: Moderado enfisema pulmonar. Leve a moderado derrame pleural bilateral asociado a atelectasias en los lóbulos inferiores. Bocio multinodular intratorácico.